Descripción de hallazgos:
Derrame pleural masivo derecho con densidad en rango líquido (10 UH). El derrame no sigue la situación declive y presenta contornos convexos compatibles con loculación. Hay una imagen de tenue mayor densidad postero-superior, de unos 5 cm., que podría corresponder a una masa. Atelectasia del lóbulo inferior derecho y parcial del lóbulo medio y el lóbulo superior. Desviación del mediastino al lado contralateral. Grandes vasos de calibre conservado. Corazón de tamaño normal. No se observan linfonodos hiliares o mediastínicos aumentados de tamaño. En el hemitórax no se observan alteraciones. Glándulas suprarrenales normales.

Impresión:
Derrame pleural masivo derecho, se sugiere complementar con estudio contrastado.